Tomografía computada de tórax
Descripción de hallazgos: Tubo de traqueostomía, bien posicionado. No se observa focos de condensación ni nódulos sospechosos. Enfisema pulmonar de predominio paraseptal en las regiones superiores. No se observa derrame pleural. Grandes vasos del mediastino de trayecto y calibre conservado. Ateroesclerosis aórtica y de tronco supraaórticos. Corazón de tamaño normal. Pericardio sin alteraciones. Linfonodos hiliares y mediastínicos de tamaño normal. Pequeña hernia de Bochdaleck bilateral con contenido adiposo.
Impresión: Ca laringe operado. Traqueostomía. Enfisema pulmonar. Ateroesclerosis aórtica.